Hallazgos:
Se logra una adecuada opacificación de la arteria pulmonar y sus ramas. Tronco de la arteria pulmonar de calibre normal (2,2 cm). Se observa un trombo en la arteria pulmonar en su rama derecha, que se continúa por la rama interlobar y compromete las ramas segmentarias de segmento medial y anterior. Corazón de tamaño normal. Árbol traqueo principal permeable. Pulmones bien insuflados. No se observan nódulos pulmonares mayores a 1 cm. Los nódulos descritos pre existentes no han aumentado de tamaño ni han variado en número. En el segmento superior del lóbulo inferior derecho se observan pequeñas densidades centro lobulillares que pudieran corresponder a algún proceso infeccioso inter recurrente. No se observa derrame pleural. No se observan linfonodos mediastínicos mayores a 10 mm. Nódulo tiroideo derecho de 18 mm.

Impresión:
Tromboembolismo pulmonar. Nódulo tiroideo derecho.